Informe de TC de tórax

Hallazgos:
Tráquea y bronquios principales permeables. Estructuras vasculares mediastínicas de trayecto y calibre normales. No se observa linfonodos mediastínicos aumentados de tamaño. Corazón de tamaño normal. Pericardio fino. Foco de condensación pulmonar parcheados bilaterales, asociados a zonas de atenuación en vidrio esmerilado y septos interlobulillares engrosados. No se observa imagen de cavitación. Escasas imágenes de enfisema paraseptal. Derrame pleural laminar bilateral.

Impresión:
Enfermedad pulmonar multifocal compatible con cuadro infeccioso. Considerar la posibilidad de germen oportunista. Derrame pleural bilateral leve